Hallazgos:
Artefacto de movimiento que limita parcialmente el examen. Árbol traqueo bronquial principal permeable. Escasas secreciones en bronquio fuente izquierdo. No se observa imágenes de condensación ni nódulos sospechosos. Algunos nódulos pulmonares calcificados, benignos. Pequeña imagen cistoìdea de 6 mm en el segmento lateral del lóbulo medio. Pericardio sin alteraciones. No se observa derrame pleural. Corazón de tamaño normal. Calcificaciones en el plano valvular aórtico. Grandes vasos mediastínicos de calibre normal. Placas ateromatosas calcificadas parietales aórticas y en vasos supra aórticos. No se observa linfonodos mediastínicos aumentados de tamaño. Secuelas de fracturas de los arcos costales anteriores izquierdos entre la 3ª y 6ª costilla. No se identifican lesiones infiltrativas evidentes. Pequeño defecto hemidiafragmático izquierdo en su aspecto anterolateral y adyacente a fracturas costales antiguas, con herniación de tejido adiposo, sin signos de complicación.

Impresión:
Pequeña hernia hemidiafragmática izquierda, sin signos de complicación. Ateromatosis calcificada aórtica y de vasos supraaórticos. Secuelas de fracturas costales izquierdas.